TC de tórax

Hallazgos:
Adecuada opacificación del tronco de la arteria pulmonar y sus ramas. No se observan defectos de llenado sugerentes de trombos. El tronco de la arteria pulmonar alcanza 20 mm de diámetro. El calibre de las arterias bronquiales se encuentra dentro del rango normal. La relación entre el diámetro del ventrículo derecho y el ventrículo izquierdo es menor a 1. No se observan adenopatías mediastínicas, derrame pericárdico ni derrame pleural. No se observan focos de condensación pulmonar. Pequeño nódulo basal posterior izquierdo de 3 mm, completamente calcificado, de aspecto benigno.

Impresión:
Examen negativo para TEP.